TC DE TÓRAX

HALLAZGOS:
Vía aérea principal permeable. No se observa focos de condensación ni nódulos pulmonares sospechosos. Nódulo subpleural basal posterior derecho con características de linfonodo, sin cambios. Superficies pleurales y pericardio sin lesiones. Corazón de tamaño normal. Grandes vasos mediastínicos de trayecto y calibre normal. No se observa linfonodos aumentados de tamaño. Esqueleto torácico sin lesiones de aspecto agresivo.

IMPRESIÓN:
Sin evidencia de diseminación torácica.